INFORME DE TC DE TÓRAX

HALLAZGOS:
Pulmones poco insuflados. Tres nódulos pulmonares de alrededor de 3 mm cada uno, presentes en el segmento posterior y lateral del lóbulo inferior izquierdo. Fenómenos hipoventilatorios en ambas bases pulmonares. Hay un foco aislado de fibrosis subpleural en la periferia del lóbulo medio. No hay signos de derrame pleural. En el mediastino no se observa adenopatías. Estructuras vasculares mediastínicas de calibre normal. Corazón de tamaño normal. No hay alteraciones pericárdicas.

IMPRESIÓN DIAGNÓSTICA:
Tres pequeños nódulos pulmonares de aspecto indeterminado. Pequeño foco de fibrosis subpleural de aspecto inespecífico.